TC DE TÓRAX

DESCRIPCIÓN DE HALLAZGOS:
Tubo endotraqueal con su extremo distal a 25 mm de la carina Catéter de Swan Ganz subclavio derecha con su extremo distal en arteria pulmonar izquierda Sutura metálica de esternotomía con cambios postquirúrgicos Leve neumomediastino. Tubos de drenaje subxifoideos con su extremo distal en mediastino en espacio prevascular y adyacente a la aurícula derecha. Tubos de drenaje pleural que ingresan subxifoifeos con sus extremos distales en tercio posterior a izquierda y tercio medio a derecha. Sonda enteral con su extremo distal en estomago. Válvula protésica aortica Traquea y bronquios principales de calibre conservado y permeables Aorta, tronco de arteria pulmonar y vasos supraaórticos de calibre conservado y permeables. Múltiples adenopatías mediastínicas de hasta 8 mm de diámetro menor. Condensación del lobuli inferior derecho con broncograma aéreo asociado a focos de condensación en segmento lateral del lóbulo medio y focos de vidrio esmerilado difuso en el lóbulo superior derecho. Foco de condensación en los segmentos posteriores del lóbulo inferior izquierdo. Leve derrame pleural bibasal

IMPRESIÓN DIAGNÓSTICA:
Hallazgos compatibles con focos de condensación multifocales. Derrame pleural bibasal Cambio postquirúrgicos de esternotomia reciente. Válvula aortica protésica.